HALLAZGOS: Vía aérea principal permeable. Ateletectasias subsegmentarias basal derecha y lingular. No se observa focos de condensación. Nódulo sólido de 6 mm en el segmento basal lateral del lóbulo inferior izquierdo (imagen 269). Nódulos calcificados en el segmento basal posterior y lateral del lóbulo inferior derecho (imágenes 251 y 256). Pequeño nódulo calcificado de 3 mm cisural derecho (imagen 187). Superficies pleurales y pericardio sin alteraciones. Corazón de tamaño normal. Grandes vasos mediastínicos de trayecto y calibre normales. Ateromatosis aórtica calcificada. No se observan linfonodos mediastínicos aumentados de tamaño. Esqueleto torácico sin lesiones.
IMPRESIÓN: Nódulo pulmonar izquierdo de aspecto indeterminado. Pequeñas atelectasias basal derecha y lingular.